Tomografía computada de tórax

Hallazgos:
Examen técnicamente adecuado, con buena opacificación de la arteria pulmonar y sus ramas. No se observa defectos de llene en el árbol arterial pulmonar compatibles con trombos. Tronco de la arteria pulmonar de 23 mm de diámetro. Cámaras cardiacas de tamaño conservado, con relación VD/VI < 1. Pericardio sin alteraciones. Restantes vasos mediastínicos de calibre normales. Como variante anatómica se observa una arteria derecha subclavia aberrante. Placas ateromatosas parcialmente calcificadas aórticas, de vasos supraaórticos y coronarios. Adenopatías paratraqueales superior derechas de hasta 14 mm y subaórtica de 24 mm. Leve derrame pleural derecho y laminar izquierdo. Árbol traqueo-bronquial principal izquierdo permeable. Moderado enfisema pulmonar centrolobulillar. Extensa masa hiliar y pulmonar derecha infiltrativa, con extensión al lóbulo superior y al inferior y al mediastino, disminuye el calibre de arterias y venas pulmonares derechas, ocluye el bronquio fuente derecho y los bronquios para el lóbulo superior y lóbulo inferior y contacta la pared lateral derecha del esófago en el tercio inferior, sin poder determinar clara infiltración. Acuñamiento anterior de los cuerpos vertebrales de D12 y L2 con aumento difuso de su densidad. Hernia hiatal, con ascenso del fondo y parte del cuerpo gástrico al tórax.

Impresión:
Examen sin evidencia de tromboembolismo pulmonar. Masa pulmonar derecha neoplásica infiltrativa, según lo descrito. Adenopatías mediastínicas. Acuñamiento y aumento difuso de la densidad de cuerpos vertebrales de D12 y L2. Hernia hiatal. Enfisema pulmonar. Ateromatosis aortocoronaria.